TC DE TÓRAX
DESCRIPCIÓN DE HALLAZGOS: Árbol traqueo-bronquial principal permeable. No se observan focos de condensación. Pequeño nódulo subpleural de 5 mm en el segmento basal posterior del lóbulo inferior izquierdo con características de un linfonodo intrapulmonar, sin cambios. No se observan nódulos sospechosos. Reexpansión parcial de la atelectasia subsegmentaria lingular visualizada en estudio previo. Superficies pleurales sin alteraciones. Corazón de tamaño normal. No se observa derrame pericárdico. Grandes vasos mediastínicos de trayecto y calibre normales. Placas de ateroma parcialmente calcificadas en el arco aórtico y aorta descendente. Nódulo alargado o leve en el mediastino anterior, bien delimitado, de aproximadamente 18 mm, sin cambios. Hernia hiatal por deslizamiento con ascenso del fondo gástrico y contenido adiposo al tórax, sin cambios. Aumento del volumen y densidad de la mama izquierda con marcadores metálicos en su espesor, impresiona discreta disminución del componente inflamatorio y de la retracción de la piel en su aspecto lateral, persistiendo el marcado engrosamiento del plano cutáneo. No se observa lesiones óseas traumáticas ni destructivas. Marcada espondilosis dorsal. Dos pequeñas lesiones osteoblásticas en cuerpo vertebral de T12, de 2 y 5 mm de aspecto no agresivo, sin cambios respecto a estudio previo. Reservorio de quimioterapia en región pectoral derecha, con extremo distal en aurícula derecha.
IMPRESIÓN DIAGNÓSTICA: Aumento de volumen de la mama izquierda de aspecto neoplásico con marcado engrosamiento del plano cutáneo. Actualmente con leve disminución del componente inflamatorio y de la retracción de las partes blandas en su aspecto lateral. No se observa de diseminación intratorácica del primario conocido. Reexpansión parcial de la atelectasia subsegmentaria de la língula. Ateromatosis aórtica. Hernia hiatal por deslizamiento. Pequeño nódulo de aspecto no agresivo del mediastino anterior, estable.